Tomografía computada de tórax
Descripción de hallazgos: Examen técnicamente adecuado, con buena opacificación del tronco de la arteria pulmonar y sus ramas principales. No se observan defectos de llene categóricos en el árbol arterial pulmonar compatibles con trombos. Tronco de la arteria pulmonar de 25 mm de diámetro. Cámaras cardiacas de tamaño conservado, con relación VD/VI < 1. Grandes vasos mediastínicos sin alteraciones. No se observan linfonodos mediastínicos aumentados de tamaño. Timo de morfología habitual para la edad. Superficies pleurales y pericardio sin alteraciones. Árbol traqueo-bronquial principal permeable. Pulmones adecuadamente insuflados, sin imágenes de condensación ni nódulos sospechosos. Esqueleto torácico sin lesiones destructivas.
Impresión diagnóstica: Examen sin evidencias de tromboembolismo pulmonar.